TOMOGRAFÍA COMPUTADA DE TÓRAX

DESCRIPCIÓN DE HALLAZGOS:
Árbol tráqueo-bronquial principal permeable. No se observa imágenes de condensación. Pequeños nódulos de hasta 3 mm en el lóbulo superior izquierdo. No se observa nódulos sospechosos. Superficies pleurales y pericardio sin alteraciones. No se observa derrame. Corazón de tamaño normal. Grandes vasos mediastínicos de trayecto y calibre conservado. Pequeñas placas de ateroma calcificadas de troncos supraaórticos y arterias coronarias. No se observa linfonodos mediastínicos aumentados de tamaño. En la pared torácica en la línea media, a nivel del pliegue intermamario, dependiente del plano dermo-epidérmico, se observa una imagen nodular redondeada, bien delimitada, de baja densidad, que mide 9 mm. No se observa lesiones óseas destructivas.

IMPRESIÓN:
Pequeños nódulos pulmonares izquierdos, de naturaleza indeterminada. Ateromatosis coronaria y de troncos supraaórticos. Nódulo dermoepidérmico de la pared torácica en línea media, posiblemente quístico, que puede ser mejor caracterizado con ultrasonido.